Informe de TC de tórax
Hallazgos: Examen técnicamente adecuado, con buena opacificación de la arteria pulmonar y sus ramas. No se observan defectos de llene en el árbol arterial pulmonar que sugieran trombos. Tronco de la arteria pulmonar de 26 mm de diámetro. Cámaras cardiacas de tamaño conservado, con relación VD/VI < 1. Pericardio fino. Grandes vasos mediastínicos de calibre normal. Aorta elongada con tenues placas cálcicas en el arco aórtico. Adenopatías retrocrurales y periesofágicas de hasta 13 mm. Linfonodo prominente paracardíaco derecho de 10 mm. Derrame pleural bilateral leve. Atelectasias subsegmentarias bibasales y en língula. Árbol traqueo-bronquial principal permeable. No se observa imágenes de condensación ni nódulos mayores de 4 mm. No se observa lesiones óseas infiltrativas. Cambios degenerativos multisegmentarios de la columna dorsal. Secuela de fractura en el tercer arco costal anterior derecho.
Impresión: Examen sin evidencias de tromboembolismo pulmonar. Adenopatías retrocrurales y periesofágicas, inespecíficas. Derrame pleural leve bilateral. Ateromatosis aórtica.